Informe de TC de tórax
Descripción de hallazgos: Árbol tráqueo-bronquial principal permeable. Finas opacidades lineales en ambos lóbulos superiores, de aspecto secuelar. No se observan nódulos pulmonares. No se observa derrame pleural. Corazón de tamaño normal. Placa ateromatosa calcificada en aorta descendente proximal. Grandes vasos mediastínicos de trayecto y calibre normal. No se observa linfonodos mediastínicos aumentados de tamaño. Nódulos tiroídeos bilaterales.
Impresión: Sin evidencias de compromiso pulmonar. Nódulos tiroídeos bilaterales.